TC de tórax
Hallazgos: Árbol traqueobronquial principal permeable. No se identifican focos de condensación ni nódulos sospechosos. Finas bandas atelectásicas en los segmentos basales del LII. Se mantiene de similares características la hernia diafragmática posterior izquierda, sin signos de complicación. No se observa derrame pleural ni neumotórax. Corazón de tamaño normal. No se observa derrame pericárdico. Grandes vasos mediastínicos de calibre normal. El tronco de la arteria pulmonar mide 22 mm. No se observan adenopatías mediastínicas. No se observan lesiones óseas de aspecto agresivo.
Impresión: Examen sin evidencia de diseminación torácica.